Informe de TC de tórax

Hallazgos:
Tráquea y bronquios principales permeables, de calibre normal. Focos de condensación extensos bilaterales difusos, con áreas en vidrio esmerilado, de predominio periférico y de lóbulos inferiores. Sin derrame pleural ni neumotórax. No se observa linfonodos mediastínicos mayores de 10 mm. Corazón de tamaño normal. Sin derrame pericárdico. Grandes vasos mediastínicos de trayecto y calibre normal. Esqueleto torácico sin lesiones infiltrativas ni traumáticas evidentes.

Impresión:
Hallazgos descritos altamente sugerentes de Neumonía por Covid.